TC de tórax

Hallazgos:
Examen técnicamente adecuado, con buena opacificación de la arteria pulmonar y sus ramas principales. Signos de repermeabilización de los defectos de llene que se observaban en examen previo en relación a los segmentos basales posterior y lateral del lóbulo inferior izquierdo. En estudio actual no se identifican nuevos defectos de llene es compatible con trombos. Tronco de la arteria pulmonar de 21 mm de diámetro. Cámaras cardiacas derechas de tamaño aumentado, con relación VD/VI > 1. Grandes vasos mediastínicos de calibre y trayecto conservados. Mínimas placas cálcicas en aorta torácica y arteria subclavia izquierda. No se observan linfonodos mediastínicos aumentados de tamaño. Superficies pleurales y pericardio sin alteraciones. Se ha resuelto el mínimo derrame pleural izquierdo. Árbol traqueo-bronquial principal permeable. Pulmones sin imágenes de condensación ni nódulos sospechosos. Opacidad nodular de morfología triangular de 6 mm paracisural izquierda en segmento superior del lóbulo inferior izquierdo, con características de un linfonodo intrapulmonar. Pequeños bandas atelectásicas basales bilaterales. Esqueleto torácico sin lesiones traumáticas ni infiltrativas evidentes.

Impresión:
Signos de repermeabilización del tromboembolismo pulmonar segmentario basal izquierdo respecto a estudio previo. Examen actual sin imágenes que sugieran tromboembolismo pulmonar agudo. Leve ateromatosis aórtica y de troncos supraaórticos.